TC de tórax

Antecedentes clínicos de nódulos pulmonares en seguimiento. Fibrosis pulmonar no UIP. Se dispone de tomografía computada previa del 7 de septiembre del 2018 para comparar. Hallazgos. Tráquea y bronquios de calibre normal, permeables. No se observan secreciones traqueobronquiales en la actualidad. Bronquiectasia cilíndricas bilaterales, sin variación. Persiste fino retículo bibasal, de carácter indeterminado, sin cambios. Nódulos calcificados bilaterales, sin variación. El nódulo en segmento basal lateral del lóbulo inferior derecho de 11 mm (imagen 206) y el nódulo del segmento apicoposterior del LSI (imagen 89) con calcificación central, no presentan cambios. Leve enfisema pulmonar bilateral y quistes , sin variación. Corazón de tamaño normal. Arteria pulmonar de 26 mm. Aorta de calibre y trayecto normal, con placa ateroma parcialmente calcificadas en las paredes. Leve ateromatosis cálcica tronco vasculares supraaórticos, sin cambios. No se han agregado adenopatías. Pequeña hernia hiatal sin variación. Lesiones hipodensas hepáticas y renales de aspecto quístico, sin variación de tamaño.

Impresión:
Enfermedad interstcial sin elementos de fibrosis, patrón indeterminado, sin cambios. Enfisema leve y quistes sin cambios. Nódulos pulmonares estables en tamaño. Nódulos calcificados de aspecto benigno.